Informe de TC de tórax
Hallazgos: Árbol traqueo-bronquial principal permeable. Pulmones hipoinsuflados. Focos de condensación atelectásicos subsegmentarios bibasales. Enfisema centrolobulillar leve. No se observan nódulos mayores de 3 mm. Corazón de tamaño levemente aumentado. Dilatación del tronco de la arteria pulmonar de 34 mm. Resto de los grandes vasos mediastínicos de trayecto y calibre normales. No se observan linfonodos mediastínicos aumentados de tamaño. Esqueleto torácico sin lesiones.
Impresión: Focos de condensación atelectásicos subsegmentarios bibasales. Enfisema centrolobulillar leve. Dilatación del tronco de la arteria pulmonar. Cardiomegalia.